INFORME DE TC DE TÓRAX

HALLAZGOS:
Examen técnicamente adecuado, con buena opacificación de la arteria pulmonar y sus ramas. En este control no se observan defectos de llene en el árbol arterial pulmonar compatibles con trombos. Tronco de la arteria pulmonar de 24 mm de diámetro. Cámaras cardiacas de tamaño conservado, con relación VD/VI < 1. Grandes vasos mediastínicos sin alteraciones, con extensas placas calcicas parietales a vasos supra aórticos, aorta torácica y arco aórtico. Estenosis crítica en el origen de la arteria subclavia izquierda, sin cambios. No se observan linfonodos mediastínicos aumentados de tamaño. Superficies pleurales y pericardio sin alteraciones. Árbol traqueo-bronquial principal permeable. Pulmones adecuadamente insuflados, sin imágenes de condensación ni nódulos. Finas densidades lineales de aspecto atelectasico bi basales. Esqueleto torácico sin lesiones. Asimetría tiroidea a expensas del lóbulo derecho, secundaria a nódulo hipodenso de 14 mm. Incidentalmente en cortes abdominales se observa lesión hipodensa renal izquierda, de aspecto quístico de 8 mm. y dilatación de la vía biliar intra y extra hepática, sin cambios.

IMPRESIÓN:
Examen sin evidencias actuales de tromboembolismo pulmonar. Ateromatosis calcica aórtica y de vasos supra aórticos. Estenosis crítica en arteria subclavia izquierda, sin cambios. Asimetría tiroidea secundaria a nódulo tiroideo derecho.